TC de tórax

Hallazgos:
Vía aérea principal permeable. Foco de condensación que compromete parte de los segmentos apical y anterior del lóbulo superior derecho. Pequeñas imágenes nodulares de relleno alveolar en la periferia del foco de condensación. Pequeñas opacidades mal delimitadas en vidrio esmerilado en los lóbulos inferiores, de predominio peribroncovascular. Algunos nódulos pulmonares derechos menores de 4 mm. Derrame pleural laminar bilateral y fenómenos atelectásicos en lóbulos inferiores. No se observa neumotórax. Grandes vasos mediastínicos de calibre conservado, con algunas placas de ateroma calcificadas parietales aórticas y troncos supraaórticos. Corazón de tamaño normal. Leve derrame pericárdico. Linfonodos supraclaviculares, cervicales inferiores e hiliares derechos de hasta 13 mm. Nódulo sólido de 15 x 17 mm en el mediastino anterior. Pequeños nódulos sólidos subcutáneos en pared torácica anterior y en la región pectoral bilaterales. Imagen nodular de 7 mm en la región paravertebral derecha a nivel de T4-T5 y focos de engrosamiento pleural o subpleural en ambos hemitorax. Alteración de la densidad ósea, con áreas líticas y otras de mayor densidad. Fracturas de aspecto antiguo del tercio proximal de la clavícula derecha y del primer arco costal anterior izquierdo. Catéter venoso subclavio derecho, con extremo en vena cava superior.

Impresión diagnóstica:
Foco de condensación del lóbulo superior derecho y opacidades en vidrio esmerilado en los lóbulos inferiores, de aspecto inflamatorio - infeccioso. Pequeños nódulos pulmonares de naturaleza indeterminada. Derrame pleural laminar bilateral y leve derrame pericárdico. Adenopatías supraclaviculares, cervicales inferiores e hiliares derechas. Nódulos sólidos en pared torácica, mediastino anterior y región paravertebral derecha, que pueden corresponder a plasmocitomas. Ateromatosis cálcica aórtica y de troncos supraaórticos. Alteración difusa de la densidad ósea y fracturas antiguas, en contexto de mieloma.